Tomografía computada de tórax
Antecedentes clínicos: Control fracturas costales derechas.
Hallazgos: Tráquea y bronquios permeables. No se observan focos de condensación o nódulos mayores de 3 mm. No se observa derrame pleural. Aorta torácica de trayecto y calibre conservado. Arteria pulmonar de calibre normal. Corazón de tamaño normal. No se observan adenopatías hiliares o mediastínicas. Fractura de la octava, novena y décima costilla derecha con signos de consolidación en evolución. Acuñamiento del cuerpo vertebral de T12 y osteocondrosis del disco intervertebral adyacente.
Impresión: Fracturas costales derechas con consolidación en evolución.